Hallazgos: Arbol traqueo bronquial principal permeable. Derrame pleural izquierdo ha aumentado de extensión con respecto al examen previo, y se ha loculado, ubicándose en la región lateral-posteroinferior y un lóculo en el aspecto antero superior de la caja torácica adyacente al mediastino. Discreto realce periférico más evidente en la región basal. Condensación y atelectasia del lóbulo inferior izquierdo de similar extensión con respecto a examen previo. Atelectasia parcial del lóbulo superior izquierda que afecta principalmente al segmento lingular. Densidades peribronquiales en vidrio esmerilado previamente descritas, persisten, sin embargo en el lóbulo inferior derecho impresionan de menor extensión. No se identifican nódulos pulmonares mayores de 4 mm. Grandes vasos mediastínicos de trayecto y calibre normales. Corazón de tamaño conservado. Linfonodos hiliares izquierdos aumentados de tamaño. No se observa atelectasia subsegmentaria basal derecha.
Impresión: Derrame pleural loculado izquierdo, posiblemente un empiema. Condensación del lóbulo inferior izquierdo, sin cambios significativos. Atelectasia parcial del lóbulo superior izquierdo asociado al derrame. Parcial regresión de las densidades en vidrio esmerilado del pulmón derecho.